Informe de TC de tórax

Descripción de hallazgos:
Árbol traqueobronquial principal permeable. Parénquima pulmonar sin imágenes de condensación. Leve retículo y opacidades en vidrio esmerilado periférico, algo más prominente hacia las bases pulmonares, língula y lóbulo medio. No se identifican elementos de panalización. Nódulo sólido 4 mm de morfología poligonal en el segmento apicoposterior del LSI, que puede corresponder a un linfonodo. Algunos nódulos calcificados benignos. No se observa derrame pleural. Pericardio sin alteraciones. Corazón de tamaño normal. Calcificaciones en vasos coronarios izquierdos. Grandes vasos mediastínicos de trayecto y calibre conservados. Escasas placas calcificadas en aorta. La arteria vertebral izquierda se origina del arco aórtico. No se observa linfonodos mediastínicos aumentados de tamaño. Linfonodo hiliar izquierdo calcificado. Hernia hiatal por deslizamiento, con contenido ascítico. No se identifican lesiones óseas traumáticas ni infiltrativas evidentes. Cambios degenerativos de la columna vertebral.

Impresión:
Signos de compromiso intersticial sin elementos de fibrosis, inespecífica. Ateromatosis aortocoronaria. Hernia hiatal.